Tomografía computada de tórax
Descripción de hallazgos: Árbol traqueo-bronquial principal permeable. No se observa focos de condensación ni nódulos pulmonares de carácter sospechoso. Atelectasias subsegmentarias en el lóbulo inferior izquierdo, en la língula y lóbulo medio. No se demostró evidencia de enfermedad pulmonar intersticial. Bulas aisladas en lóbulo inferior derecho. Nódulo subpleural de 3 mm en el lóbulo inferior derecho (imagen 241) con características de linfonodo. No se observa derrame pleural ni neumotórax. Superficie pericárdica sin alteraciones. Corazón de tamaño normal. Grandes vasos mediastínicos de calibre y trayecto normales. Tronco de la arteria pulmonar mide 24 mm. Calcificación en el ostium de ambas arterias coronarias No se observan linfonodos mediastínicos aumentados de tamaño. Esqueleto torácico sin lesiones traumáticas ni infiltrativas evidentes. Esófago torácico sin alteraciones tomográficas. En los cortes del hemiabdomen superior se observa una imagen de aspecto quístico de 25 mm en el riñón izquierdo.
Impresión diagnóstica: Ateromatosis coronaria. Lesión de aspecto quístico en el riñón izquierdo.